TC de tórax

Hallazgos:
Árbol tráqueo-bronquial principal permeable. Grandes vasos mediastínicos de trayecto y calibre normal. Pulmones regularmente insuflados, opacidades periféricas lineales, reticulares, algunas áreas periféricas con imágenes de panalización y bronquiectasias. Enfisema acinar y paraseptal. Dos pequeños nódulos de 5mm en el lóbulo medio. No se observa focos de condensación pulmonar. No hay evidencia de neumotórax ni derrame pleural. Adenopatías mediastínicas pre-aórticas de hasta 7mm en su eje menor. Corazón de tamaño normal, sin derrame pericárdico. Signos de hernia hiatal descritos en TC de Abdomen contemporáneo. Enfisema subcutáneo y disección de los planos musculares de la pared toraco - abdominal en el flanco derecho.

Impresión:
Hallazgos compatibles con extensa fasceitis necrotizante ya descrita en TC de Abdomen y Pelvis. Signos de enfermedad pulmonar difusa con elementos de fibrosis y enfisema. Adenopatías mediastínicas inespecíficas. Pequeños nódulos pulmonares de carácter indeterminado